Informe de TC de tórax
Descripción de hallazgos: Traquea y bronquios principales permeables, con algunas secreciones en su lumen. No se observan imágenes de condensación ni nódulos sospechosos. Opacidades lineales periféricas de aspecto residual en lóbulo inferior izquierdo y língula. Escasas imágenes de enfisema con un quiste de 36 mm en lóbulo inferior izquierdo, sin cambios respecto a examen previo. No se observa derrame pleural. Leve engrosamiento pleural basal izquierdo, residual. Corazón de tamaño normal. Pericardio sin alteraciones. Grandes vasos mediastínicos de trayecto y calibre conservado. Placa ateromatosa aortocoronarias. No se observan linfonodos mediastínicos aumentados de tamaño. Esqueleto torácico sin lesiones destructivas.
Impresión: Engrosamiento pleural leve y bandas parenquimatosas residuales izquierdas. Leve enfisema pulmonar con una bula de mayor tamaño basal izquierdo, sin cambios. Aterosclerosis aórtica y coronaria.